INFORME DE TC DE TÓRAX
HALLAZGOS: Examen limitado por artefacto de movimiento. Árbol tráqueo-bronquial principal permeable. Grandes vasos mediastínicos de calibre normal. Variante anatómica con origen de la arteria carótida primitiva izquierda desde el tronco arterial braquiocefálico derecho. Aorta elongada. Placas de ateroma calcificado en arco aórtico y arterias coronarias. Pulmones bien insuflados, sin imágenes de condensación. Nódulos pulmonares bilaterales, el mayor de 7 mm en el segmento apico posterior del lóbulo superior izquierdo. No se observa derrame pleural. Linfonodos mediastínicos de tamaño normal. Corazón de tamaño normal. Espondilosis dorsal.
IMPRESIÓN: Nódulos pulmonares bilaterales de naturaleza indeterminada. Ateromatosis aórtica y de arterias coronarias.